Descripción de hallazgos:
Tráquea y bronquios principales permeables. No se observan imagen de condensación ni nódulos sospechosos. Nódulo calcificado basal izquierdo de 7 mm, benigno. Retículo subpleural en ambos campos pulmonares, de distribución periférica y con compromiso predominante bibasales y en segmentos superiores de ambos lóbulos inferiores. Los cambios descritos se acompañan de opacidad en vidrio esmerilado así como también de bronquiectasias y bronquiolectasias por tracción de similar distribución, estas últimas más abundante en ambos lóbulos inferiores. No se observan elementos categóricos de panalización. Pericardio sin alteraciones. No se observa derrame pleural. Aorta con placas ateromatosas parcialmente calcificadas en arco y porción descendente, Vasos supraaórticos tortuosos y con placas ateromatosas parcialmente calcificadas. Dilatación del tronco de la arteria pulmonar que mide 35 mm. También se observa dilatación de arterias segmentarias. Corazón de tamaño normal.. Calcificaciones en el plano valvular aórtico y en vasos coronarios. Adenopatía subcarinal de 12 mm, inespecífica.. Algunas calcificaciones en linfonodos paratraqueales y subcarinales. no se observan adenopatías cervicales inferiores o axilares. Aumento de densidad de aspecto nodular en la mama izquierda que debe corresponder a la lesión neoplásica conocida. Esqueleto torácico sin lesiones infiltrativas evidentes. Cambios degenerativos en columna dorsolumbar.

Impresión:
Signos de enfermedad pulmonar intersticial fibrosante, con patrón de posible UIP. Dilatación del tronco de la arteria pulmonar, posiblemente en contexto de hipertensión pulmonar. Ateromatosis aorto coronaria y de vasos supraaórticos.